Descripción de hallazgos:
Examen técnicamente adecuado, con buena opacificación de la arteria pulmonar y sus ramas. No se observan defectos de llene en el árbol arterial pulmonar compatibles con trombos. Tronco de la arteria pulmonar de 21 mm de diámetro. Cámaras cardiacas de tamaño conservado, con relación VD/VI < 1. Grandes vasos mediastínicos sin alteraciones. Placas de ateroma mixtas en el arco aórtico y aorta descendente No se observan linfonodos mediastínicos aumentados de tamaño. Leve derrame pleural izquierdo con placa pleural calcificada en el aspecto posterior del segmento superior del lóbulo inferior izquierdo. Leve derrame pleural derecho. Leve a moderado neumomediastino que se extiende disecando diseca planos cervicales bajos. Enfisema subcutáneo de la pared torácica posterolateral izquierda. Tubo de drenaje que transcurre por espacio pararrenal posterior con extremo distal apoyado en el diafragma izquierdo. Árbol traqueo-bronquial principal permeable. No se observa imágenes de condensación ni nódulos sospechosos. Atelectasias subsegmentarias en ambos lóbulos inferiores y en la língula. Leve neumoperitoneo. Pequeña hernia hiatal con ascenso de parte del fondo gástrico al tórax. Aumento de volumen de la tiroides en forma difusa. Esqueleto torácico sin lesiones destructivas.

Impresión:
Examen sin evidencias de tromboembolismo pulmonar. Leve a moderado neumomediastino que diseca los planos cervicales bajos. Enfisema subcutáneo de la pared torácica posterolateral izquierda, con tubo de drenaje cuyo extremo distal se apoya en el diafragma. Leve derrame pleural bilateral, con placa pleural calcificada a izquierda. Correlacionar con antecedentes. Neumoperitoneo leve. Bocio tiroideo. Ateromatosis aórtica. Pequeña hernia hiatal.